Informe de TC de tórax

Hallazgos:
Árbol traqueo- bronquial principal permeable. Pequeño divertículo traqueal. No se observa focos de condensación ni nódulos sospechosos. No se observa signos de enfermedad pulmonar intersticial. Superficies pleurales y pericardio sin alteraciones. Corazón de tamaño normal. Grandes vasos mediastínicos de trayecto y calibre normales. No se observa linfonodos mediastínicos aumentado de tamaño. Esqueleto torácico sin lesiones traumáticas ni destructivas. Pequeño nódulo suprarrenal derecho de 10 mm con densidad de 10 UH, compatible con adenoma.

Impresión diagnóstica:
Sin hallazgos de significado patológico específico.